Informe de TC de tórax

Hallazgos:
Examen técnicamente adecuado, con buena opacificación de la arteria pulmonar y sus ramas. No se observan defectos de llene en el árbol arterial pulmonar compatibles con trombos. Tronco de la arteria pulmonar de 34 mm de diámetro. Cámaras cardiacas de tamaño conservado, con relación VD/VI < 1. Leve derrame pericárdico. Aorta de calibre conservado, con calcificaciones parietales. No se observan linfonodos mediastínicos mayores de 10 mm. Árbol traqueo-bronquial principal permeable. Pulmones sin imágenes de condensación. Nódulo subsólido localizado en el segmento posterior del lóbulo superior derecho, de 9 mm, sin cambios en relación a examen de abril de 2013. Densidades nodulares centrolobulillares pulmonares bilaterales difusas, mayores en los lóbulos superiores. No se observa derrame pleural. Pequeñas hernias diafragmáticas posteriores con contenido adiposo.

Impresión diagnóstica:
Examen sin evidencias de tromboembolismo pulmonar. Aumento de calibre de la arteria pulmonar, sugerente de hipertensión pulmonar. Leve derrame pericárdico. Nódulo subsólido del lóbulo superior derecho sin cambios significativos. Densidades centrolobulillares pulmonares bilaterales, que pudieran estar en contexto de hipertensión pulmonar o de bronquiolitis respiratoria.